Informe de TC de tórax

Hallazgos:
Examen técnicamente adecuado, con buena opacificación de la arteria pulmonar y sus ramas. No se observa defectos de llene en el árbol arterial pulmonar compatibles con trombos agudos o crónicos. Árbol traqueobronquial principal permeable. Leve aumento del diámetro traqueal, hasta 22 mm. Mucosidad en bronquio principal derecho. Extensa distorsión de la arquitectura pulmonar caracterizado por bronquiectasias por tracción, predominando en zonas media e inferior y panalización bilateral, que predomina en el pulmón derecho. Opacidades en vidrio esmerilado parchado bilateral en las zonas de fibrosis y tenue mosaico, opacidades en vidrio esmerilado en el parénquima respetado del lóbulo superior izquierdo. Enfisema paraseptal apical leve. No se observa focos de condensación ni derrame pleural. Superficies pleurales y pericárdica sin alteraciones. Corazón de tamaño normal. Grandes vasos mediastínicos de trayecto normal, el tronco de la arteria pulmonar mide 31 mm. Ateromatosis de vasos supraaórticos, aorta y circulación coronaria. No se observa hematoma intramural, flap de disección ni cambios inflamatorios periaórticos. Linfonodos subaórticos, paratraqueales inferiores y subcarinales de hasta 11mm. Algunos linfonodos mediastínicos e hiliares se encuentran calcificados. Esqueleto óseo torácioco sin lesiones de aspecto traumático o infiltrativas. Hernia hiatal por deslizamiento. Quistes corticales renales izquierdos.

Impresión diagnóstica:
Enfermedad pulmonar difusa fibrosante avanzada. Adenopatías mediastínicas. Hernia hiatal. Ateromatosis supraaórtica y aortocoronaria.